Informe de TC de tórax

Hallazgos:
Vía aérea principal permeable. No se observa imágenes de condensación. Nódulos pulmonares (5), el de mayor tamaño mide 6 mm., ubicado en el segmento superior del lóbulo inferior derecho. No se identifica derrame pleural ni neumotórax. Grandes vasos mediastínicos de calibre y trayecto normales. Corazón de tamaño normal. No se identifica linfonodos mediastínicos ni hiliares mayores de 10 mm.

Impresión diagnóstica:
Nódulos pulmonares bilaterales de naturaleza indeterminada.